Informe de TC de tórax

Hallazgos:
Adquisición en espiración. Árbol traqueo-bronquial principal permeable. Tubo traqueal con extremo a 28 de la carina. En este control se han hecho evidentes nódulos con halo en vidrio esmerilado, uno de ellos cavitado, de 21 mm, en el lóbulo superior derecho. Han disminuido los focos de relleno alveolar y vidrio esmerilado. Atelectasias pasivas basales bilaterales. Derrame pleural bilateral leve. Derrame pericárdico leve. Corazón de tamaño normal. Grandes vasos mediastínicos de trayecto y calibre normales. No se observan linfonodos mediastínicos aumentados de tamaño. Esqueleto torácico sin lesiones traumáticas ni infiltrativas evidentes. Catéter central derecho con extremo en vena cava superior. Sonda enteral con extremo infradiafragmático.

Impresión:
Nódulos pulmonares bilaterales que dado los antecedentes clínicos sugieren aspergillosis angioinvasiva. Derrame pleural bilateral leve. Derrame pericárdico leve.